Descripción de hallazgos:
Árbol traqueo-bronquial principal permeable. Algunas secreciones traqueales. Tubo de traqueostomía a 49 mm de la carina. Extensos focos de condensación que comprometen a los segmentos posterior del lóbulo superior derecho, medial del lóbulo medio, segmentos superior y basal medial, lateral y posterior del lóbulo inferior derecho, y en los segmentos superior y basal posterior del lóbulo inferior izquierdo. En el restante campo pulmonar se identifican opacidades en vidrio esmerilado con distribución centrolobulillar y en árbol en brote. No se identifican nódulos mayores de 6 mm. Leve derrame pleural derecho y mínimo derrame pleural izquierdo, con densidad líquida y sin signos de loculación. Pericardio sin alteraciones. Corazón de tamaño normal. Grandes vasos mediastínicos de trayecto y calibre normales. Múltiples linfonodos paraaórticos, subaórticos, paratraqueales inferiores bilaterales, subcarinales e hiliares bilaterales, de hasta 17 mm. Esqueleto torácico sin lesiones.

Impresión diagnóstica:
Extensos focos condensación bilaterales asociado a opacidades en vidrio esmerilado con distribución centrolobulillar y en árbol en brote, compatibles con proceso inflamatorio infeccioso, indispensable descartar germen oportunista. Leve derrame pleural bilateral. Múltiples adenopatías mediastínicas e hiliares bilaterales, de aspecto reactivo.